Hallazgos: Vía aérea principal permeable. Pequeña atelectasia subsegmentaria en segmento basal lateral derecho. No se observan nódulos pulmonares mayores de 4 mm. Superficies pleurales sin alteraciones. Leve desplazamiento del corazón por depresión del esternón y pared torácica. Pericardio sin alteraciones. Grandes vasos mediastínicos de trayecto y calibre normal. No se observan linfonodos mediastínicos aumentados de tamaño. Esqueleto torácico sin lesiones traumáticas ni infiltrativas. Depresión del esternón a nivel de la apófisis xifoidea con disminución del diámetro anteroposterior del tórax a ese nivel. Indice de Haller de 2.72
Impresión diagnóstica: Pectus excavatum.